TC DE TÓRAX

DESCRIPCIÓN DE HALLAZGOS:
Árbol traqueo-bronquial principal permeable. No se identifica focos de condensación. Nódulos pulmonares subsólidos bilaterales de distribución aleatoria, el de mayor tamaño de 7 mm en el lóbulo superior derecho (imagen 71), sin cambios de tamaño. Los restantes nódulos subsólidos no muestran variación significativa de tamaño, todos miden entre 3 a 5 mm. No han aparecido otros nódulos pulmonares. No se observa derrame pleural ni neumotórax. Superficies pleurales y pericardio sin alteraciones. Corazón de tamaño normal. Grandes vasos mediastínicos de trayecto y calibre normales. Arteria subclavia derecha aberrante, como variante anatómica. No se observa linfonodos mediastínicos aumentados de tamaño. Pequeñas imágenes óseas líticas de contornos bien delimitados, m principalmente en el esqueleto axial, sin cambios. Lesión hipodensa hepática de 16 mm en segmento V, sin cambios, no caracterizable en este estudio no contrastado.

IMPRESIÓN DIAGNÓSTICA:
Nódulos pulmonares subsólidos bilaterales estables en tamaño y número.